Hallazgos:
Árbol tráqueo-bronquial principal permeable. Grandes vasos mediastínicos de trayecto y calibre normal. Calcificaciones parietales aorticas. Pulmones bien insuflados, sin imágenes de condensación ni nódulos. No se observa derrame pleural. No se observa linfonodos mediastínicos aumentados de tamaño. Corazón de tamaño normal. Calcificaciones en territorio de arterias coronarias

Impresión diagnóstica:
Sin evidencias macroscopicas de diseminación de su enfermedad de base. Ateromatosis calcica aortica y coronaria.